Informe de TC de tórax
Hallazgos: Árbol traqueo-bronquial principal permeable, con dilatación difusa de la tráquea y bronquios principales, así como dilatación bronquial cilíndrica y varicosa en lóbulos superiores. Secreciones en el lumen del bronquio fuente derecho. Pulmones sin nódulos sospechosos evidentes. Extensas opacidades en vidrio esmerilado con engrosamiento septal en patrón en empedrado que comprometen todos los segmentos pulmonares, de leve predominio periférico, basal y posterior. Pequeños focos de condensación periféricos en lóbulos superiores. Superficies pleurales y pericardio sin alteraciones. Corazón de tamaño normal. Calcificaciones del plano valvular aórtico. La aorta ascendente mide 40 mm. Finas calcificaciones parietales aórticas. Adenopatía paratraqueales inferiores bilaterales e hiliar izquierda de hasta 15 mm. Esqueleto torácico sin lesiones infiltrativas. Cambios degenerativos de la columna vertebral. Secuelas de fracturas costales anteriores a derecha.
Impresión: Hallazgos tomográficos altamente sugerentes de neumonía por COVID-19. Adenopatías mediastínicas e hiliar izquierda. Ateromatosis aórtica. Leve dilatación de aorta ascendente. Dilatación traqueo-bronquial y bronquiectasias bilaterales.